INFORME DE TC DE TÓRAX

HALLAZGOS:
Tráquea y bronquios principales permeables. Campos pulmonares bien expandidos. No hay focos de contusión pulmonar. No hay derrame pleural ni pericárdico. Corazón de tamaño normal. No hay fracturas costales ni dorsales. Llama la atención ascenso de la unión esófago gástrica.

IMPRESIÓN:
Ascenso de la unión esófago gástrica que puede estar en el contexto de hernia hiatal.